HALLAZGOS:
Vía aérea central permeable. Bronquiectasias cilíndricas de predominio en LSD y LM. Tapones mucosos en lóbulos superiores. Patrón en mosaico difuso, con áreas de atrapamiento aéreo en adquisición en espiración. No se observa focos de condensación. Nódulo sólido de 7 mm en el segmento anteromedial de LII (imagen 241) previamente medía 5 mm. Nódulo sólido de 3 mm en el segmento basal lateral del LID (imagen 215), sin cambios. Nódulo poligonal de 3 mm en el segmento apical del LSD (imagen 108) sugerente de linfonodo intrapulmonar. Pequeños nódulos calcificados bilaterales, benignos. Superficies pleurales sin alteraciones. Corazón de tamaño aumentado a expensas del VI. Marcapasos prepectoral izquierdo con tres electrodos continuos con extremos distales en AD VD y VI. No se observa derrame pericárdico. Calcificaciones coronarias. Tronco de la arteria pulmonar mide 31mm. Aorta de calibre normal con placas de ateroma cálcicas en su pared y la de troncos supraaórticos. No se observa adenopatías mediastínicas. Hernia hiatal por deslizamiento. Aumento de tamaño de la tiroides en forma difusa. Calcificación de 20 mm en lecho vesicular y otra de 12 mm posterior al colédoco de aspecto residual, sin cambios. Aneurismas arteriales esplénicos calcificados. Dilatación de la vía biliar extrahepática hasta 10 mm en colédoco, sin cabios. Nódulos suprarrenales bilaterales de 11 mm a derecha y 21 mm a izquierda sin cambios. No se observa lesiones óseas de aspecto agresivo.

IMPRESIÓN DIAGNÓSTICA:
Enfermedad de la vía aérea pequeña sugerente de bronquiolitis constrictiva. Nódulo pulmonar en LII de leve mayor tamaño. Se sugiere controlar con TC en 6-12 meses. Cardiomegalia leve de predominio izquierdo. Ateromatosis aortocoronaria y de troncos supraaórticos. Dilatación leve del tronco de la arteria pulmonar, que puede estar en contexto de hipertensión pulmonar. Pequeña hernia hiatal. Bocio tiroideo. Resto del estudio sin cambios significativos que consignar.